TC DE TÓRAX
DESCRIPCIÓN DE HALLAZGOS: Artefacto de movimiento que limitan parcialmente la evaluación. Árbol traqueo-bronquial principal permeable. Opacidades reticulares intralobulilares periféricas basales de predominio posterior. Bronquiectasias y bronquiloectasias por tracción de predominio en lóbulos inferiores. No se observan focos de condensación, micronódulos o signos de atrapamiento aéreo. Nódulo de 2 mm en segmento posterior del lóbulo superior derecho. Superficies pleurales y pericardio sin alteraciones. Corazón de tamaño normal. Calcificaciones a nivel de las arterias coronarias. Grandes vasos mediastínicos de trayecto y calibre normales. Calcificaciones parietales en arco aórtico y aorta descendente. No se observan linfonodos mediastínicos aumentados de tamaño. Esqueleto torácico sin lesiones traumáticas ni infiltrativas evidentes. Espondilosis dorsal. Pequeña hernia hiatal.
IMPRESIÓN: Hallazgos compatibles con enfermedad pulmonar intersticial con patrón de posible UIP. Ateromatosis calcificada aórtica y coronaria.